Tomografía computada de tórax
Hallazgos: Tronco de arteria pulmonar de calibre normal. Ramas intrapulmonares permeables sin evidencia de tromboembolismo. Corazón de tamaño normal sin dilatación de VD. Aorta torácica de calibre normal. No hay adenopatías mediastínicas. No observo alteraciones de la pleura, ni pericardio. Tráquea y grandes bronquios permeables, de calibre normal, pulmones insuflados, sin imágenes de condensación ni nódulos.
Impresión: Estudio sin evidencia de tromboembolismo pulmonar.